Descripción de hallazgos:
Árbol traqueo-bronquial principal permeable. Parénquima pulmonar sin imágenes de condensación. No han aparecido nódulos pulmonares sospechosos. Superficie pleural y pericardio sin alteraciones. Corazón y grandes vasos mediastínicos sin alteraciones. No se observa linfonodos mediastínicos ni axilares aumentados de tamaño. Múltiples lesiones óseas osteoblásticas y osteolíticas conocidas difusas en el esqueleto torácico, con predominio de las lesiones blásticas. No se observa fracturas

Impresión diagnóstica:
Compromiso óseo difuso en el contexto de enfermedad de base.